Informe de TC de tórax

Hallazgos:
Tráquea y bronquios principales de calibre conservado y permeables. Aorta, tronco de la arteria pulmonar y vasos supraaórticos de calibre conservado y permeables. Placa ateromatosa calcificada en el arco aortico. Cámaras cardiacas sin alteraciones. No se observan linfonodos mediastínicos aumentados de tamaño. Numerosos nódulos pulmonares bilaterales, sin cambios significativos. El de mayor tamaño en el segmento medial del lobulo medio de 8.6 mm.

Impresión:
Nódulos pulmonares sin variaciones.